TC de tórax
Hallazgos: Árbol traqueo-bronquial principal permeable. No se observa focos de condensación. Disminución de volumen de los lóbulos inferiores más acentuado a derecha. Persiste el patrón reticular bilateral, mayor en pulmón derecho, de predominio subpleural y en lóbulos inferiores, asociado a bronquiectasias por tracción. Se han agregado escasas áreas de vidrio esmerilado y micronódulos en el segmento apical del LSD. Existen escasas opacidades en vidrio esmerilado adyacentes a las zonas de reticulado. No se observa panalizacion. No se observan signos de atrapamiento aéreo. Se observan 4 nódulos sólidos de hasta 4 mm en el campo pulmonar derecho. Superficies pleurales y pericardio sin alteraciones. Corazón de tamaño normal. Grandes vasos del mediastino de trayecto y calibre normales. Calcificación en la bifurcacion subclavia - carotida común derecha. Aorta con calcificaciones parietales. Linfonodos mediastínicos, el mayor de hasta 11 mm, sin cambios respecto al control. Nódulos tiroideos en ambos lóbulos e istmo, ya presentes en examen previo. Aplastamiento de la plataforma superior de T12
Impresión: Enfermedad pulmonar intersticial fibrosa, sin atributos característicos de neumonía intersticial usual. El patrón plantea el diagnóstico diferencial entre NSIP y causas secundarias (toxicidad a nitrofurantoina y alveolitis extrínseca entre otras) Pequeños nódulos pulmonares derechos sin cambios. Ateromatosis aortica. Nodulos tiroideos.